TC DE TÓRAX

HALLAZGOS:
Árbol traqueo-bronquial principal permeable. Pulmones sin imágenes de condensación ni nódulos sospechosos. Áreas de retículo subpleural asociado a bronquiectasias y bronquielectasias por tracción, con gradiente ápico-basal en ambos campos pulmonares. Incipiente panalización de bases pulmonares y língula. Llama la atención respeto subpleural del reticulado de las regiones superiores y la presencia algunos micronódulos periféricos. En las bases se observa relativo respeto del compromiso intersticial. No se observan signos de atrapamiento aéreo. Superficies pleurales y pericardio sin alteraciones. Corazón de tamaño normal. Grandes vasos mediastínicos de calibre normales. Como variante anatómica la arteria carótida común izquierda presenta origen en tronco braquiocefálico derecho. Placas ateromatosas calcificadas aórticas y de vasos supraaórticos. No se observan linfonodos mediastínicos aumentados de tamaño. Esqueleto torácico sin lesiones traumáticas ni infiltrativas.

IMPRESIÓN:
Enfermedad pulmonar intersticial difusa, con elementos de fibrosis, sin características típicas de una UIP. En el diagnóstico diferencial se sugiere considerar una neumonitis por hipersensibilidad crónica. Ateromatosis aórtica.